TC de tórax
Hallazgos: Vía aérea principal permeable. Una lesión nodular del segmento apicoposterior del lóbulo superior izquierdo aumentado de tamaño, medía 5- 6 mm en controles anteriores y actualmente mide 10 mm. Otras imágenes nodulares pequeñas no presentan variaciones. Bronquiectasias por tracción, retículo intralobulillar y engrosamiento septal irregular de predominio hacia las bases y posterior, de similar extensión y características respecto a estudio previo. No se observa derrame pleural ni pericárdico. Corazón de tamaño normal. Electrodos de marcapasos instalado en región pectoral izquierda continuos, con extremo distal en aurícula y ventrículo derechos. Grandes vasos mediastínicos de trayecto y calibre normal. El tronco de la arteria pulmonar mide hasta 28 mm de diámetro. Ateromatosis cálcica del arco aórtico y arterias coronarias. Reservorio de quimioterapia en el plano subcutáneo pectoral derecho, con extremo distal en la VCS. Disminución de calibre del tronco braquiocefálico derecho. No se identifican adenopatías mediastínicas. Nódulos tiroideos izquierdos, hipodensos respecto al parénquima No se observa lesiones óseas traumáticas ni destructivas.
Impresión: Aumento de tamaño de un nódulo pulmonar en el LSI. Enfermedad pulmonar fibrosa con patrón de posible UIP, sin cambios. Nódulos tiroideos izquierdos, estables. Ateromatosis aórtica y arterias coronarias.